Hallazgos: Tráquea y bronquios permeables, de calibre normal. Extensas áreas de aumento de densidad en vidrio esmerilado en el parénquima pulmonar y condensación en las regiones posteriores de ambos lóbulos inferiores concordantes con antecedente de neumonía por neumocistis. No se observan nódulos ni quistes pulmonares. Extenso neumomediastino y enfisema subcutáneo en la pared torácica y el cuello. Grandes vasos de trayecto y calibre normal. No se observan defectos de llene en el territorio vascular pulmonar. El tronco de la arteria pulmonar, mide 31 mm. Corazón de tamaño normal. Pericardio sin alteraciones. Linfonodos hiliares y mediastínicos normales.
Impresión: Neumonía por pneumocistis Jiroveci. No se observan hallazgos de tromboembolismo pulmonar. Extenso neumomediastino y enfisema subcutáneo de pared torácica y cervical. Aumento de calibre de la arteria pulmonar que puede estar en el contexto de una hipertensión pulmonar.